Descripción de hallazgos: Árbol traqueo-bronquial principal permeable. Cánula de traqueotomía con extremo distal a 48 mm de la carina, ingresando por aspecto lateral derecho de la tráquea subglótica. Asimetría en las astas del hueso hioides, con mayor volumen y esclerosis del componente derecho, que presenta algunas áreas osteolíticas, en relación con infiltración neoplásica según examen previo. Pulmones sin imágenes de condensación Múltiples pequeños nódulos pulmonares sólidos, algunos calcificados de hasta 4 mm, sin cambios significativos respecto a estudio previo. Nódulos pulmonares bilaterales, con calcificaciones periféricas de hasta 4 mm (imágenes 126, 159, 203) Superficies pleurales y pericardio sin alteraciones. Corazón de tamaño normal. Grandes vasos mediastínicos de trayecto y calibre normales. Linfonodos cervicales inferiores y paratraqueales superiores e inferiores derechos aumentados de tamaño, el mayor alcanza 21 mm en su eje corto, algunos presentan calcificaciones en su periferia, no muestran cambios significativos de tamaño. Foco esclerótico en la quinta costilla derecha, sin cambios respecto a estudio previo.
Impresión: Nódulos pulmonares bilaterales, sin cambios. Adenopatías cervicales inferiores y mediastínicas, sin cambios significativos. Foco de esclerosis costal derecha, sin cambios.